TC de tórax
Hallazgos: Árbol traqueo-bronquial principal permeable. Resolución de las opacidades en vidrio esmerilado y focos de relleno alveolar peribroncovascular bilaterales. No se observa focos de condensación ni nódulos sospechosos. Muy fino retículo subpleural bibasal, inespecífico. Superficies pleurales y pericardio sin alteraciones. Corazón de tamaño normal. Grandes vasos mediastínicos de trayecto y calibre normal. No se observa adenopatías mediastínicas. Esqueleto torácico sin lesiones traumáticas ni destructivas.
Impresión: Resolución del compromiso alveolar bilateral visible en estudio previo.